TC de tórax
Hallazgos: Árbol traqueo - bronquial principal permeable. Leve dilatación bronquial cilíndrica en las regiones basales. Signos de enfermedad pulmonar intersticial caracterizado por aumento atenuación en vidrio esmerilado, retículo peribroncovascular y periférico, de leve predominio en las regiones medias. Se asocian algunos focos de fibrosis caracterizado por bronquiectasias por tracción y retículo en lóbulo medio, língula y ambos lóbulos inferiores. No hay presencia de panal, focos de condensación ni micronódulos. Superficies pleurales de grosor normal, sin derrame. No se observa derrame pericárdico. Corazón de tamaño normal. Ateromatosis coronaria. Aorta de calibre y trayecto conservado, con placas ateromatosas en el cayado, aorta descendente y de segmentos proximales de vasos supraaórticos. Arteria pulmonar de calibre y trayecto conservado. No se observan linfonodos mediastínicos aumentados de tamaño. Fractura con acuñamiento anterior del cuerpo vertebral de T12. Espondilosis multisegmentaria y signos de osteocondrosis dorso - lumbar. Lesión calcificada en segmento VI hepático, no caracterizable en este estudio sin contraste. Clips quirúrgicos en vía biliar. Dilatación calcificada de hasta 10 mm, que impresiona corresponder a vasos esplénicos.
Impresión: Signos de enfermedad pulmonar intersticial con algunos elementos de fibrosis, con patrón radiológico indeterminado. Bronquiectasias cilíndricas basales. Ateromatosis aórtica y de vasos supraaórticos. Fractura con acuñamiento anterior del cuerpo vertebral de T12.